Informe de TC de tórax
Hallazgos: Tráquea y bronquios principales de calibre conservado y permeables. Aorta de calibre conservado y permeable, con algunas placas de ateromatosis cálcica. Arteria pulmonar y vasos supraaórticos de calibre conservado y permeables. Cavidades cardíacas de tamaño normal. Parénquima pulmonar de adecuada densidad. Pequeño nódulo calcificado menor de 3 mm en el segmento basal lateral del lóbulo inferior derecho. No se observan focos de condensación. Derrame pleural laminar basal izquierdo. No se observan linfonodos mediastínicos aumentados de tamaño.
Impresión: Derrame pleural laminar basal izquierdo.